INFORME DE TC DE TÓRAX

HALLAZGOS:
Artefacto de movimiento respiratorio que dificulta evaluación de estructuras torácicas. Árbol traqueo bronquial principal permeable. No se observa signos de condensación ni nódulos mayores a 4 mm. Superficies pleurales y pericardio sin alteraciones. Corazón de tamaño normal. Grandes vasos mediastínicos de trayecto y calibre normal, con algunas pequeñas calcificaciones parietales del arco aórtico y troncos supraaórticos. No se observa linfonodos mediastínicos aumentados de tamaño. No se observa lesiones óseas traumáticas ni destructivas. Pequeña hernia hiatal por deslizamiento.

IMPRESIÓN:
Ateromatosis aórtica y de troncos supraaórticos. Pequeña hernia hiatal.